Informe de TC de tórax

Hallazgos:
Árbol tráqueo-bronquial principal permeable. Arteria pulmonar mide 30 mm a nivel del tronco. Aorta permeable y de calibre normal. Bandas atelectásicas bibasales. No se observa derrame pleural ni neumotórax. No se observa linfonodos mediastínicos aumentados de tamaño. Corazón de tamaño normal. Burbujas de gas en relación al plano muscular de la pared torácica inferior izquierda. Moderado neumoperitoneo.

Impresión:
Bandas atelectásicas bibasales Enfisema del plano muscular de la pared torácica izquierda. Moderado neumoperitoneo.